Informe de TC de tórax

Hallazgos:
Árbol tráqueo-bronquial principal permeable. Pulmones adecuadamente insuflados. No se observa imágenes de condensación ni nódulos de aspecto sospechoso. Superficies pleurales y pericardio sin alteraciones. Corazón de tamaño normal. Grandes vasos mediastínicos de trayecto y calibre normales. Arteria subclavia derecha aberrante como variante. Tronco de la arteria pulmonar de 22 mm de diámetro. No se observa linfonodos mediastínicos aumentados de tamaño. Linfonodos cervical inferior izquierdo levemente aumentada tamaño, mide 10 mm Esqueleto torácico sin lesiones destructivas.

Impresión:
Linfonodo cervical inferior izquierdo levemente aumentado de tamaño.